Informe de TC de tórax
Hallazgos: Árbol traqueobronquial principal permeable. Parénquima pulmonar sin imágenes de condensación. Nódulo sólido no calcificado de 6 mm. en el segmento basal lateral del lóbulo inferior derecho (imagen 264). Superficies pleurales y pericardio sin alteraciones. Corazón de tamaño normal. Grandes vasos mediastínicos de trayecto y calibre normales. No se observa linfonodos mediastínicos aumentados de tamaño. No se aprecia lesiones óseas traumáticas ni destructivas.
Impresión diagnóstica: Nódulo pulmonar de naturaleza indeterminada.